Tomografía computada de tórax
Hallazgos: Árbol traqueo-bronquial principal permeable. Pulmones sin imágenes de condensación ni nódulos de aspecto sospechoso. No se identifica derrame pleural ni neumotórax. Corazón de tamaño normal. Pericardio sin alteraciones. Calcificaciones coronarias y clips quirúrgicos por cirugía de revascularización miocárdica. Grandes vasos mediastínicos de trayecto y calibre normales. Placas ateromatosas calcificadas aórticas y de vasos supraaórticos. No se observan linfonodos mediastínicos aumentados de tamaño. Cambios degenerativos de la columna dorsolumbar a nivel multisegmentario. Alambres de esternotomía continuos.
Impresión diagnóstica: Ateromatosis aórtica, coronaria y de vasos supraaórticos.